Informe de TC de tórax

Descripción de hallazgos:
Árbol tráqueo-bronquial principal permeable. Condensación y atelectasia de ambos lóbulos inferiores. Discreto engrosamiento del intersticio apical bilateral. Derrame pleural bilateral de leve cuantía. No se observa linfonodos mediastínicos aumentados de tamaño. Corazón de tamaño normal. Grandes vasos mediastínicos de trayecto y calibre normal.

Impresión:
Condensación y atelectasia en ambas bases pulmonares. Derrame pleural de leve cuantía bilateral. El engrosamiento intersticial apical puede estar en contexto de edema pulmonar inicial.